Informe de TC de tórax
Descripción de hallazgos: Tráquea y bronquios principales permeables. Pulmones adecuadamente insuflados. No se observan imágenes sugerentes de focos de condensación ni nódulos. No se observa derrame pleural. Corazón de tamaño conservado. Grandes vasos mediastínicos de calibre normal. Catéter de quimioterapia que ingresa por vena yugular derecha, con extremo distal localizado en atrio derecho. No se observan adenopatías mediastínicas. Nódulos tiroideos hipodensos en lóbulo izquierdo. No se observan lesiones óseas traumáticas ni destructivas. Nódulo de densidad grasa, bien definido, de 8 mm, localizado en el espesor del músculo pectoral mayor izquierdo, probablemente lipoma.
Impresión diagnóstica: Examen sin hallazgos patológicos pulmonares. Nódulos tiroideos, que se sugiere estudiar dirigidamente con ecotomografía.